Hallazgos: Traqueostomía sin cambios. Se retira el catéter venoso central derecho. Escaso contraste en vasos yugulares, que limita la evaluación de trombosis, aunque la vena yugular derecha no muestra cambios significativos de calibre. Catéter venoso izquierdo en vena cava superior. Sonda enteral con extremo distal infradiafragmático. Ya no se identifica neumotórax izquierdo. Se han hecho evidentes algunos focos de relleno alveolar peribroncovasculares en los segmentos basales del lóbulo inferior derecho. Atelectasia parcial de los lóbulos inferiores, algo mayor a izquierda. Disminución del derrame pleural derecho, actualmente leve. Persiste el leve derrame a izquierda. El contenido hemático extrapleural basal izquierdo con extensión periaórtica descendente, ha disminuido levemente de espesor. Cambios postquirúrgicos con defecto diafragmático posteromedial izquierdo y ascenso del tejido adiposo omental al tórax, el cual presenta un discreto aumento de densidad aunque no muestra colecciones. Colección líquida peri aorta descendente, sin cambios significativos. Corazón de tamaño normal. Mínimo líquido pericárdico. No se observa linfonodos mayores de 10 mm. Edema de las partes blandas toracoabdominales izquierdas.
Impresión diagnóstica: Han aparecido pequeños focos de relleno alveolar en el lóbulo inferior derecho, de aspecto inflamatorio infeccioso. Resolución del neumotórax izquierdo. Disminución de cuantía del derrame pleural a derecha. Cambios postquirúrgicos de reemplazo de aorta y defecto diafragmático posteromedial izquierdo, sin cambios significativos. Se ha retirado la vía venosa yugular derecha. Resto del estudio sin cambios significativos.